Hallazgos:
Examen técnicamente adecuado, con buena opacificación de la arteria pulmonar y sus ramas. En la arteria pulmonar principal izquierda se identifica un gran trombo excéntrico que ocluye aproximadamente un 70% del vaso, no visible en el estudio previo. En las ramas de la arteria pulmonar para los segmentos basales laterales de ambos lóbulos inferiores persisten unas pequeñas imágenes hipodensas lineales, algunas excéntricas. Arterias bronquiales dilatadas hasta 3 mm, sin cambios significativos. Tronco de la arteria pulmonar de 26 mm de diámetro. Cámaras cardiacas de tamaño conservado, con relación VD/VI < 1. Grandes vasos mediastínicos de trayecto y calibre conservado. Ateromatosis aórtica y de vasos supraaórticos. Opacidades en vidrio esmerilado basales bilaterales asociado a tenue engrosamiento de paredes bronquiales que por estar en contexto inflamatorio infeccioso. Nódulos sólidos parcialmente calcificados de 9 mm en el segmento basal anterior del lóbulo inferior derecho (imagen 206) y de 6 mm en el segmento superior del lóbulo inferior derecho (imagen 154), de aspecto no agresivo, sin cambios. Atelectasias cicatriciales en lóbulo medio y lóbulo inferior izquierdo. Mínimo enfisema centrolobulillar. Superficie pleural sin alteraciones. No se identifica linfonodos mediastínicos aumentado de tamaño. Esqueleto torácico sin lesiones traumáticas ni destructivas.

Impresión:
Signos de tromboembolismo pulmonar crónico. Opacidades en vidrio esmerilado bibasales con leve engrosamiento bronquial que pueden tener un origen inflamatorio infeccioso. Resto del estudio signos nuevos hallazgos significativos que consignar.